Descripción de hallazgos: Árbol tráqueo-bronquial principal permeable y de calibre conservado Bronquiectasias cilíndricas bilaterales que predominan en lóbulos inferiores. Compromiso insterticial pulmonar caracterizado por leve patrón reticular fino, bronquiolectasias por traccion, opacidades lineales e interfases irregulares de predominio periférico y en el tercio inferior de ambos pulmones,. Grandes vasos mediastínicos de trayecto y calibre normal. La aorta presenta escasas calcificaciones en su pared. En su porción ascendente mide 30mm, y en la descendente 18mm. El tronco de la arteria pulmonar mide 23mm. Corazón de tamaño normal No se observa adenopatías mediastínicas Pequeños nódulos pulmonares de 6 mm en el lóbulo medio, y de 8 mm en el segmento lingular superior, ambos sin variaciones significativas respecto de estudio previo. No se observa focos de condensación No se observa derrame pleural ni neumotórax
Impresión: Nódulos pulmonares de aspecto benigno, pues no han variado en 2 años. Enfermedad pulmonar intersticial estable.